Descripción de hallazgos: Árbol traqueo bronquial principal permeable. Parénquima pulmonar, con areas de aumento de atenuación en vidrio esmerilado centrolobulillares en segmentos posterior de LSD y segmento basal posterior de LID. Engrosamiento difuso de las paredes bronquiales. Superficies pleurales sin alteraciones. Aorta descendente mide 28 mm. Resto de los vasos mediastínicos de calibre normal. No se observan imágenes de defectos de llene de la arteria pulmonar ni de sus ramas pulmonares. Corazón de tamaño normal. Pericardio sin alteraciones. No se observan linfonodos mayores a 10 mm. Esqueleto torácico sin altreraciones. En cortes abdominales se ve quiste renal derecho.
Impresión diagnóstica: Examen sin signos de tromboembolismo actual. Alteracion difusa de la via aerea de patron hipersecretor.